INFORME DE TC DE TÓRAX
HALLAZGOS: Árbol traqueo-bronquial principal permeable. Ha aparecido un nódulo sólido de 7 mm en el segmento basal posterior del lóbulo inferior derecho (imagen 257). Dos nódulos con patrón de calcificación benigna de 2 mm en el segmento anterior del lóbulo superior derecho (imagen 139) sin cambios. Superficies pleurales sin alteraciones. Corazón de tamaño normal. No se identifica derrame pericárdico. Grandes vasos mediastínicos de calibre y trayecto conservado. Leve ateromatosis en el arco aórtico. No se identifican adenopatías hiliares, mediastínicas ni axilares. Esqueleto torácico sin lesiones destructivas. Cambios degenerativos de la columna dorso - lumbares, que han aumentado.
IMPRESIÓN: Aparición de un nódulo sólido en la base pulmonar derecha, de naturaleza indeterminada. Leve ateromatosis aórtica.